TC de tórax

Descripción de hallazgos:
Tráquea y bronquios principales permeables. No se observa imagen de condensación. Finas opacidades reticulares subpleurales en bases pulmonares, que disminuyen parcialmente con el prono. Engrosamiento nodular subpleural de 5 mm en segmento basal posterior derecho (imagen 255 e imagen 30 en prono), de mayor tamaño respecto a estudio previo (antes de 3 mm). Nódulos sólidos, algunos de morfología triangular, aplanados o adosados a estructuras vasculares, de entre 2 y 5 mm localizados en los segmentos basal lateral del LID (imagen 188), en el segmento basal posterior del lóbulo inferior izquierdo (imagen 239), en la língula (imagen 216), en el segmento lateral de lóbulo medio (imagen 202) y en el segmento basal posterior del lóbulo inferior izquierdo (imagen 247), que posiblemente corresponden a linfonodos intrapulmonares, sin cambios significativos. No se observa derrame pleural. Pericardio sin alteraciones. Grandes vasos mediastínicos de calibre y trayecto normal. Origen conjunto de la arteria carótida común izquierda y del tronco braquiocefálico izquierdo, como variante anatómica. Linfonodos mediastínicos menores de 10 mm. No se identifica linfonodos axilares ni hiliares aumentadas de tamaño. Corazón de tamaño normal. Esqueleto torácico sin lesiones de aspecto infiltrativo ni destructivas evidentes.

Impresión:
Pequeño nódulo subpleural basal izquierdo, de mayor tamaño respecto a estudio previo. Se sugiere controlar. Resto de los nódulos pulmonares estables. Ha aparecido un fino retículo subpleural bibasal, inespecífico. Puede estar en contexto de quimioterapia.